HALLAZGOS:
Traquea y bronquios principales permeables. Persisten las escasas opacidades irregulares y reticulares periféricas en ambos lóbulos inferiores, asociadas a bronquiectasias por tracción, sin panal. Las opacidades en vidrio esmerilado, centrolobulillares y septos engrosados que sugerían un cuadro inflamatorio han desaparecido. No observo imagenes de condensacion ni nódulos pulmonares mayores de 3mm. Grandes vasos mediastinicos de trayecto y calibre conservado. Placas de ateroma calcificadas en aorta toracica. Corazon de tamaño norma. Pericardio sin alteraciones. Adenopatias subaortica calcificada. Resto de linfonodos mediastinicos sin altertaciones.

IMPRESIÓN DIAGNÓSTICA:
Escasos elementos de fibrosis pulmonar cortical, sin atributos de especificad, sin cambios. Remisión de las opacidades que sugerían un cuadro inflamatorio focal asociado. Ateroesclerosis aortica.